Hallazgos:
Tráquea y bronquios fuentes permeables. Masa pulmonar sólida redondeada, de bordes bien definidos, que mide aproximadamente 49 x 49 x 44 mm, ubicada en los segmentos basales del lóbulo inferior izquierdo, con escaso realce tras la administración del medio de contraste, que compromete las estructuras broncovasculares adyacentes y se asocia a atelectasia hacia distal. Fenómenos atelectásicos en lóbulo medio, língula y lóbulos inferiores. No se observa derrame pleural. Grandes vasos mediastínicos de calibre conservado, con placas de ateroma mixtas parietales aórticas y en troncos supraaórticos. Corazón de tamaño normal. Calcificaciones en arterias coronarias. No se observa derrame pericárdico. Linfonodos mediastínicos paratraqueales superiores izquierdos e inferiores bilaterales, prevasculares, subaórticos, subcarinales, periesofágicos, paraaórticos e hiliares izquierdos, aumentados de tamaño, los mayores en la región periesofágica de hasta 15 mm. Imágenes focales hepáticas en el lóbulo derecho, la de mayor tamaño aproximadamente 64 mm. Nódulos suprarrenales bilaterales sólidos de 23 mm a derecha y de 15 mm a izquierda. Nódulo sólido adosado a la cara abdominal del diafragma a izquierda de aproximadamente 10 mm. Disminución de altura de la plataforma superior de T11 y T12.

Impresión diagnóstica:
Masa pulmonar en lóbulo inferior izquierdo de aspecto neoplásico. Adenopatías mediastínicas bilaterales e hiliares izquierdas. Nódulos sólidos suprarrenales y nódulo diafragmático izquierdo, sugerentes de implantes secundarios. Lesiones focales hepáticas de naturaleza indeterminada. Ateromatosis cálcica aórtica, de troncos supraaórticos y arterias coronarias.